Hallazgos:
Examen técnicamente adecuado, con buena opacificación de la arteria pulmonar y sus ramas. No se observan defectos de llene en el árbol arterial pulmonar compatibles con trombos. Tronco de la arteria pulmonar de 26 mm de diámetro. Cámaras cardiacas de tamaño conservado, con relación VD/VI < 1. Grandes vasos mediastínicos sin alteraciones. Ateromatosis de la aorta descendente, del cayado y de los segmentos proximales de las arterias supraaórticas, sin cambios. No se observan linfonodos mediastínicos aumentados de tamaño. No se observa derrame pleural ni pericárdico. Árbol traqueobronquial principal permeable, con engrosamiento difuso de las paredes bronquiales, con contenido mucoso en algunos segmentos. Enfisema paraseptal y centrolobulillar sin cambios. Se observan focos de condensación. Nódulo sólido en el segmento lateral del lóbulo medio sin cambios. Esqueleto torácico sin lesiones. Catéter de hemodiálisis con extremo distal en vena cava superior.

Impresión diagnóstica:
Examen sin para TEP. Enfisema septal y paraseptal de similar magnitud que estudio previo. Nódulo en lóbulo medio derecho sin cambios.